Informe de TC de tórax

Descripción de hallazgos:
Arbol traqueobronquial principal permeable. Grandes vasos mediastínicos de trayecto y calibre normales. Ateromatosis cálcica a nivel del arco aórtico, anillos valvulares y arterias coronarias. Catéter venoso central con extremo distal en vena cava superior. Corazón aumentado de tamaño. Leve derrame pericárdico. Pulmones hipoinsuflados. Tubo endotraqueal con extremo distal a aproximadamente 4,4 cm de la carina. Se observan múltiples focos de condensación atelectásica de mayor cuantía a nivel de los segmentos posteriores del campo pulmonar derecho y segmentos basales de ambos campos lóbulos inferiores, asociados a múltiples focos de relleno alveolar y opacidades en vidrio esmerilado bilaterales. Se observan granulomas calcificados en ambos lóbulos superiores, sin cambios. Leve derrame pleural bilateral. No se observa neumotórax. Adenopatía paratraqueal izquierda de 10 mm.

Impresión:
Focos de condensación a nivel de los segmentos posteriores derechos y de ambos lóbulos inferiores de mayor cuantía a derecha asociados a opacidades en vidrio esmerilado y leve derrame pleural bilateral. Ateromatosis cálcica aórtica, de anillos valvulares y de arterias coronarias. Cardiomegalia asociada a leve derrame pericárdico. Granulomas calcificados pulmonares. Ginecomastia bilateral.